Hallazgos:
Árbol traqueo-bronquial principal permeable. No se observa focos de condensación ni nódulos pulmonares de carácter sospechoso. Nódulo sólido de 8 mm en el segmento superior del lóbulo inferior derecho (imagen 121) asociado a opacidades en vidrio esmerilado y bronquiectasias por tracción, que comprometen dicho segmento y el segmento posterior del lóbulo superior derecho. Nódulo sub pleural de 8 mm (imagen 75) en el segmento posterior del LSD y otro pequeño nódulo de 2 mm (imagen 145) en el segmento lateral del LM. Superficies pleurales y pericárdica sin alteraciones. Corazón de tamaño normal. Grandes vasos mediastínicos de calibre y trayecto normales. Placas de ateroma parcialmente calcificadas, de superficie irregular en el arco aórtico y aorta descendente. Calcificaciones en las arterias coronarias. No se observa linfonodos mediastínicos aumentados de tamaño. Esqueleto torácico sin lesiones traumáticas ni infiltrativas evidentes.

Impresión:
Nódulos pulmonares y opacidades en vidrio esmerilado de naturaleza indeterminada, pudieran ser de naturaleza inflamatoria, se sugiere control precoz (2 a 3 meses) con tomografía computada. Ateromatosis aorto-coronaria.